DESCRIPCIÓN DE HALLAZGOS: Se obtiene contraste adecuado del tronco de la arteria pulmonar y sus ramas. No se observa defectos de llene sugerentes de trombo. El tronco de la arteria pulmonar se observa de calibre normal (2.8 cm)., sin embargo, se observa ramas arteriales intrapulmonares dilatadas y de trayecto tortuoso dilatación , particularmente en el lóbulo superior izquierdo. Derrame pleural a derecha insinuado en el plano de la cisura mayor. Importante ascenso de la cupula frenica derecha, Focos de condensación en el lóbulo inferior derecho, lóbulo medio y segmento lingular inferior (estos eran visibles en tomografia computada del año 2009) Atelectasia subsegmentarias en el lóbulo superior derecho, posiblemente secuela de neumonitis actínica. Bandas atelectásicas en el lóbulo inferior izquierdo. Aumento de tamaño de camaras cardiacas derechas y aurícula izquierda. Electrodos marcapasos en aurícula y ventrículo derecho. Calificaciones en el anillo de la válvula mitral y aórtica. Calcificaciones en arterias coronarias. Calcificaciones en las paredes aórticas. No se observa linfonodos mediastínicos aumentados de tamaño.
IMPRESIÓN DIAGNÓSTICA: Signos sugerentes de hipertensión pulmonar. Examen negativo para tromboembolismo pulmonar. Focos de condensación pulmonar bilaterales, posiblemente por fenómenos de atelectasia pasiva secundario al ascenso diafragmatico.